Tomografía computada de tórax

Hallazgos:
Árbol traqueo - bronquial principal permeable. No se observa focos de condensación. Nódulo sólido poligonal subpleural en el segmento lateral del lóbulo medio de 6 mm, con características de linfonodo intrapulmonar. Otros pequeños nódulos calcificados de hasta 3 mm , sin significado patológico. No se observa nódulos de carácter sospechoso. Superficies pleurales sin alteraciones. Corazón de tamaño normal. Leve derrame pericárdico. Grandes vasos mediastínicos de trayecto y calibre habituales. Pequeña placa de ateroma cálcicas en el del tronco braquiocefálico derecho. No se observa adenopatías mediastínicas, hiliares ni axilares. No se observa lesiones óseas traumáticas ni destructivas evidentes en el esqueleto torácico.

Impresión:
Leve derrame pericárdico.